TC DE TÓRAX

HALLAZGOS:
Se logra adecuado adecuada opacificación de la arteria pulmonar y sus ramas segmentarias. No se observan defectos de llene luminales sugerentes de trombo. Arteria pulmonar de calibre normal a nivel de la bifurcación. Cámaras cardiacas aumentadas de tamaño normal, sin desviación septal Grandes vasos mediastínicos de trayecto y calibre normal. Árbol tráqueo-bronquial principal permeable. Pulmones regularmente insuflados, con condensación atelectásica de segmentos basales del LID. Múltiples nódulos y masas difusamente distribuidos. La más grande en el segmento basal posterior derecho de 47 mm, con centro necrótico. Engrosamiento difuso del intersticio de porciones basales del LII, compatible con linfangitis carcinomatosa. Derrame pleural bilateral de leve cuantía, de predominio derecho. No se observa neumotórax. Linfonodos mediastínicos de hasta 7 mm. Se identifica dilatación de la vía biliar intra y extrahepática, con colédoco visible de hasta 14 mm. Nódulo denso de 17 mm en glándula suprarrenal derecha.

IMPRESIÓN:
Examen sin evidencias de tromboembolismo pulmonar actual. Signos de diseminación neoplásica intratoracica con probable nódulo metastático suprarrenal derecho. Leve derrame pleural bilateral. Dilatación moderada de la vía biliar. Se sugiere evaluar dirigidamente.